TC de tórax

Hallazgos:
El árbol tráqueo bronquial principal se observa permeable. Nódulo del segmento lingular superior de 2,52 cm (medía 2.4 cm.). Nódulo segmento apicoposterior del lóbulo superior izquierdo de 11 mm de diámetro (medía 0.9 mm) Nódulo del segmento basal lateral del lóbulo inferior izquierdo de 2 x 1,4 cm, sin cambios significativos. Nódulo del segmento basal lateral del lóbulo inferior izquierdo de 1.6 cm., sin cambios significativos. Nódulo del segmento basal medial del lóbulo inferior derecho de 1,6 cm, sin cambios significativos. Nódulo del segmento basal anterior del lóbulo inferior derecho de 1,7 cm, sin cambios significativos. Nódulo del segmento lateral del lóbulo medio de 1,6 cm, sin cambios significativos. Nódulo del segmento medial del lóbulo medio de 1,7 cm, sin cambios significativos. Nódulo del segmento posterior del lóbulo superior derecho de 1,5 cm (medía 1,4 cm). Los restantes nódulos pulmonares menores de 1 cm. de diámetro no han experimentado crecimiento significativo. Una adenopatía mediastínica pre-vascular creció de 2 cm. de diámetro, sin cambios significativos Las estructuras vasculares mediastínicas no presentan alteraciones salvo algunas placas calcificadas en las paredes aórticas. Cámaras cardíacas de tamaño normal. No se observa derrame pleural. No se observa derrame pericárdico.

Impresión:
Control de metástasis pulmonares sin cambios significativos respecto de examen previo.